Tomografía computada de tórax
Descripción de hallazgos: Árbol traqueo-bronquial principal permeable. Pulmones adecuadamente insuflados, sin imágenes de condensación. Nódulos pulmonares bilaterales de distribución al azar, los mayores mal definidos, algunos con halo en vidrio esmerilado, de predominio en lóbulo superior derecho, el de mayor tamaño mide 12 mm (imagen 112). Superficies pleurales y pericardio sin alteraciones. Corazón de tamaño normal. No se observa adenopatías mediastínicas. Adenopatía hiliar derecha de 12 mm. Adenopatías cervicales inferiores derechas de hasta 35 mm en el eje menor. Masa en el plano muscular de la pared torácica derecha, aparentemente en relación al pectoral menor, de densidad de partes blandas, mal delimitada, con algunas áreas hipodensas de aspecto necrótico, que se extiende a la región axilar y cervical inferior, mide aproximadamente 15 x 11 x 16 cm, asociada a adenopatías satélite de hasta 15 mm y aumento de la densidad del tejido celular subcutáneo adyacente, compatible con edema. No se obtiene representación de la vena subclavia derecha y hay desarrollo de circulación colateral en la pared torácica de este lado, No se observaba adecuado plano de clivaje con planos musculares adyacentes. Imágenes osteolíticas en los arcos costales 4º, 5to y sexto derechos, en esta última costilla con una pequeña lesión de partes blandas de 25 mm a nivel de unión condrocostal.
Impresión: Masa torácica derecha de aspecto neoplásico asociada a adenopatías regionales, compromiso osteolítico costal y nódulos pulmonares bilaterales sugerentes de implantes secundarios. Considerar entre los diagnósticos posibles sarcoma de partes blandas.